Tomografía computada de tórax
Descripción de hallazgos: La masa visualizada en el lóbulo inferior izquierdo no presenta cambios de morfología ni tamaño al comparar con estudio anterior. Persisten las adenopatías mediastínicas sin cambios. Enfisema pulmonar. Imágenes de aspecto fibroso en el lóbulo superior izquierdo, sin variaciones. Corazón de tamaño normal. Placas de calcio en arterias coronarias.
Impresión: Masa de aspecto neoplásico en el lóbulo inferior izquierdo sin cambios al comparar con estudio anterior. Adenopatías mediastínicas. Enfisema pulmonar.